TC de tórax
Hallazgos: Árbol traqueo-bronquial principal permeable. Leve ascenso diafragmático derecho. Atelectasias segmentarias del lóbulo medio y lóbulo inferior derecho. Pequeño nódulo pulmonar de 2 mm en el segmento superior del lóbulo inferior izquierdo (imagen 112). No se identifica derrame pleural ni pericárdico. Corazón de tamaño normal. Grandes vasos mediastínicos de trayecto y calibre normales. No se visualiza la glándula tiroides. Cambios postquirúrgicos en las partes blandas cervicales inferiores anteriores. A nivel cervical inferior, posterior y paratraqueal derecho se identifica una masa de 17 x 24 x 41 mm, que presenta realce heterogéneo. Esta lesión mantiene un plano de clivaje con la tráquea y desplaza ligeramente el esófago hacia la izquierda, sin infiltrarlo. Adyacente y hacia anterior, se identifica un nódulo con similar comportamiento con el contraste, de 8 mm. Otros linfonodos cervicales inferiores aumentados de tamaño, el mayor de 12 mm de eje mayor, en el grupo yugular izquierdo (IV). Esqueleto torácico sin lesiones traumáticas ni destructivas. Lesión focal hepática hipovascular en el segmento VI de 11 mm y dos pequeños quistes de aspecto simple en segmento VII.
Impresión: Masa sólida cervical inferior derecha, de aspecto neoplásico, que puede corresponder a recidiva o remanente tumoral. Adenopatías cervicales bilaterales. Pequeño nódulo pulmonar izquierdo, de naturaleza indeterminada. Atelectasias segmentarias derechas. Lesión focal hepática derecha de naturaleza indeterminada.